Tomografía computada de tórax

Hallazgos:
Tráquea, bronquios principales permeables. No observo adenopatías mediastínicas, hiliares, ni supra claviculares. Los pulmones son de transparencia conservada, sin compromiso intersticial. Nódulo subpleural de 3 mm en el segmento ápico posterior del lóbulo superior izquierdo. Corazón de tamaño normal. Vasos del mediastino de calibre y trayecto conservado.

Impresión:
Pequeño nódulo subpleural, que puede corresponder a un linfonodo, en el lóbulo superior izquierdo.